Tomografía computada de tórax
Hallazgos: Tráquea y bronquios principales permeables. Traqueocele en la región superior de 13 mm de diámetro. Bronquios principales de calibre normal y permeables. En el mediastino los grandes vasos tienen configuración y calibre conservado. En región paracardíaca se observa un linfonodo aumentado de tamaño de 7 mm. En la región más baja del tórax se observa otra adenopatía de 15 mm de diámetro. No se observan otros linfonodos mediastínicos o hiliares aumentados de tamaño. No observo adenopatías axilares o en las regiones supraclaviculares. Pequeño nódulo tiroideo izquierdo de 6 mm, hipodenso.
Impresión diagnóstica: Traqueocele. Adenopatías paracardíacas. Pequeño nódulo tiroideo izquierdo como hallazgo incidental.